INFORME DE TC DE TÓRAX
HALLAZGOS: Árbol tráqueo-bronquial principal permeable. Grandes vasos mediastínicos de trayecto y calibre normal. Abundantes placas calcificadas en las paredes aorticas. Aorta descendente alongada y de trayecto tortuoso. Tronco arterial braquiocefálico tortuoso. Tenues opacidades en vidrio esmerilado en las bases pulmonares, inespecíficas, posiblemente por hipoinsuflación. Pequeños nodulos pulmonares calcificados de aspecto residual. Tambien se observa algunos nodulos pequeños adosados a la superficie pleural, compatibles con linfonodos intrapulmonares. No se observa derrame pleural. No se observa linfonodos mediastínicos aumentados de tamaño. Cámaras cardiacas discretamente aumentadas de tamaño. Electrodo marcapasos en pared libre del ventrículo derecho.
IMPRESIÓN: Examen sin imágenes sugerentes de diseminación intratoracica de su enfermedad de base. Ateromatosis calcica aortica.